Informe de TC de tórax
Antecedentes clínicos: Bronquitis recurrente. Obs bronquiectasias. Crepitaciones en la base izquierda.
Hallazgos: Tráquea y bronquios permeables. Leve engrosamiento bronquial bilateral en los lóbulos inferiores con algunas secreciones bronquiales en el lado izquierdo. No se observan focos de condensación. Opacidades en vidrio esmerilado de aspecto nodular en la región basal izquierda, con algunos nódulos con morfología de árbol en brote o agrupados. No se observa derrame pleural. Arteria pulmonar de calibre conservado. Aorta torácica trayecto y calibre normal. No se observan adenopatías hiliares o mediastínicas. Corazón de tamaño normal. Linfonodos cervicales inferiores y axilares normales. Pequeña hernia hiatal por deslizamiento. Estructura ósea sin lesiones destructivas o infiltrativas.
Impresión diagnóstica: Signos de bronquiolitis infecciosa en la base de izquierda. Pequeña hernia hiatal.